Informe de TC de tórax

Hallazgos:
Árbol tráqueo-bronquial principal permeable. Secreciones en el lumen de la tráquea. Atelectasias en el segmento posterior del lóbulo superior derecho y en las regiones posteriores de los lóbulos inferiores. Persisten los pequeños nódulos bilaterales de hasta 4 mm, sin cambios en tamaño ni número. No se observa derrame pleural ni pericárdico. Corazón de tamaño normal. Grandes vasos mediastínicos de trayecto y calibre conservado. No se observa linfonodos mediastínicos mayores a 10 mm. Las lesiones líticas en la 4° y 5° costilla son de mayor tamaño. Las lesiones líticas de los cuerpos vertebrales han aumentado de tamaño, en especial la de T4. Se ha hecho evidente acuñamiento del cuerpo vertebral T2, con colapso de al menos 50% del cuerpo vertebral, con presencia de un componente de partes blandas que determina compresión del canal raquídeo por su aspecto anterior y lateral derecho a este nivel. La lesión lítica de la escápula derecha ha aumentado de tamaño con componente de partes blandas asociado. Ha aparecido una lesión osteolítica en el tercio medio del cuerpo del esternón. Catéter de quimioterapia con extremo distal en vena cava superior.

Impresión diagnóstica:
Lesiones óseas de aspecto metastásico de mayor extensión y tamaño que en estudio previo, destacando acuñamiento de T2 ,con componente de partes blandas que determina compresión anterior del canal raquídeo. Nódulos pulmonares bilaterales de naturaleza indeterminada sin cambios.